INFORME DE TC DE TÓRAX

HALLAZGOS:
Adecuado contraste de arteria pulmonar y ramas segmentarias. No se observan defectos de llene sugerentes de trombos. Tronco de la arteria pulmonar de calibre normal, mide 23 mm. Cámaras cardiacas de tamaño normal, sin desviación de septo y con relación VD/VI menor a 1. Aorta de calibre normal, con placas de ateroma parietales calcificadas y en troncos supraaórticos, los que se encuentran elongados. Árbol tráqueo-bronquial principal permeable. Fenómenos atelectásicos en los lóbulos inferiores. Tenues opacidades reticulares en la periferia de los lóbulos superiores y lóbulo medio, inespecíficas. Quiste pulmonar de 11 mm en segmento basal posterior izquierdo. No se observa derrame pleural ni neumotórax. Pequeños focos de engrosamiento pleural en lóbulos superiores, con una calcificación gruesa a derecha. Linfonodos mediastínicos e hiliares levemente aumentados de tamaño. Pequeña hernia hiatal por deslizamiento. Imagen focal hepática hipodensa de 9 mm.

IMPRESIÓN DIAGNÓSTICA:
Examen sin evidencias de tromboembolismo pulmonar. Ateromatosis cálcica de la aorta y troncos supraaórticos.